TC de tórax
Hallazgos: Árbol tráqueo-bronquial principal permeable. Grandes vasos mediastínicos de trayecto y calibre normal. Pulmones bien insuflados, sin imágenes de condensación. Mínimo enfisema paraseptal. Nódulo de 3 mm en el segmento posterior del lóbulo superior derecho, estable respecto a exámenes previos. No se observa derrame pleural. No se observa linfonodos mediastínicos aumentados de tamaño. Corazón de tamaño normal. Nódulo tiroideo izquierdo hipodenso de 25 mm. estable en tamaño.
Impresión: Nódulo de 3 mm en el lóbulo superior derecho, estable. Nódulo tiroideo izquierdo.